Descripción de hallazgos: Tráquea y bronquios principales permeables. Importante ascenso del hemidiafragma derecho que determina atelectasia pasiva del lóbulo medio y lóbulo inferior derecho. No se observan focos de condensación, nódulos ni masas pulmonares. En ambos pulmones se observa un leve reticulado periférico que podría ser signo de una enfermedad intersticial inicial. Grandes vasos de configuración y calibre conservado. Corazón de tamaño normal. No se observa linfonodos hiliares o mediastínicos aumentados de tamaño. Glándulas suprarrenales normales. En los cortes visibles del abdomen no se observan procesos expansivos.
Impresión: Ascenso del hemidiafragma derecho con aspecto de una parálisis diafragmática. Atelectasia pasiva del lóbulo inferior derecho y del lóbulo medio.